Tomografía computada de tórax

Descripción de hallazgos:
Árbol traqueo-bronquial principal permeable. Pulmones adecuadamente insuflados, sin imágenes de condensación ni vidrio esmerilado. Nódulos pulmonares sólidos (imágenes 141, 174, 194, 216, , 231, 252) en lóbulo superior derecho y lóbulo medio, de hasta 5 mm. Fina banda atelectásica subsegmentaria basal izquierda. Superficies pleurales y pericardio sin alteraciones. Corazón de tamaño normal. Calcificaciones coronarias. Grandes vasos mediastínicos de trayecto y calibre normales. Ateromatosis calcificada de aorta y vasos supraaórticos. No se observan linfonodos mediastínicos aumentados de tamaño. Esqueleto torácico sin lesiones de aspecto agresivo.

Impresión:
Examen sin evidencias de neumonía. Pequeños nódulos pulmonares derechos, indeterminados. Ateromatosis aortocoronaria y de vasos supraaórticos.